TC de tórax

Descripción de hallazgos:
Examen técnicamente adecuado, con buena opacificación de la arteria pulmonar y sus ramas. No se observa defectos de llene en el árbol arterial pulmonar compatibles con trombos. Tronco de la arteria pulmonar de 27 mm de diámetro. Leve dilatación de las aurículas. Relación VD / VI menor de 1. Ateromatosis parcialmente calcificada aórtica, de troncos supraaórticos y arterias coronarias. Calcificaciones en los velos de la válvula aórtica. Leve derrame pleural bilateral, mayor a izquierda. No se observa derrame pericárdico. Árbol traqueo-bronquial principal permeable. Enfisema paraseptal leve y centroacinar moderado. Engrosamiento de las paredes bronquiales difusa, mayor en lóbulos inferiores. Obstrucción del lumen de los bronquios segmentarios y subsegmentarios del lóbulo superior izquierdo. En el segmento apico-posterior del lóbulo superior izquierdo, se identifica una masa pulmonar sólida periférica, de bordes espiculados, que mide 38 x 25 x 32 mm, con realce heterogéneo, predominantemente hipodensa, determina leve retracción pleural. Algunos nódulos pulmonares bilaterales, el mayor de 11 mm en el segmento basal posterior del LII (imagen 225). Focos de condensación bilaterales peribroncovasculares de predominio periférico, comprometen todos los lóbulos, siendo mayores en los lóbulos inferiores, varios presentan leve respeto lobulillar y morfología arciforme, están rodeados por escaso vidrio esmerilado. Adenopatías mediastínicas retrotraqueales, paratraqueales superiores derechas e inferiores bilaterales, subaórticas, subcarinales, del ligamento pulmonar bilaterales, paraesofágica inferior izquierda, paracardíaca y retrocrural izquierda e hiliares bilaterales, así como supraclaviculares izquierdas, todas con centro hipodenso, de hasta 18 mm. Las adenopatías hiliares izquierdas determinan leve disminución de calibre de las ramas de la arteria pulmonar. Ginecomastia bilateral. Esqueleto torácico sin evidencia de lesión traumática ni destructiva.

Impresión diagnóstica:
Examen sin evidencias de tromboembolismo pulmonar. Masa pulmonar de aspecto neoplásico del LSI, asociada a nódulos pulmonares bilaterales y adenopatías supraclaviculares, mediastínicas e hiliares bilaterales. Neumonía multifocal bilateral, pudiera ser de origen infeccioso o neoplásico. Leve derrame pleural bilateral, mayor a izquierda. Enfisema pulmonar. Dilatación de las aurículas. Ateromatosis aorto-coronaria.